Tomografía computada de tórax
Antecedentes clínicos de leucemia mieloide aguda en QT. Síndrome febril en paciente neutropénico. Se dispone de tomografía computada del 17 de noviembre del 2018 para comparar. Hallazgos. Artefacto por movimiento respiratorio, que disminuye la calidad de imagen. Tráquea y bronquios de calibre normal, permeables. No se han agregado lesiones nodulares pulmonares ni áreas de condensación. No hay evidencias de derrame pleural. Corazón de tamaño normal. Grandes vasos mediastínicos de calibre conservado. Se ha instalado catéter venoso yugular derecho con extremo distal en vena braquiocefálica ipsilateral. No se han agregado adenopatías. No se han agregado lesiones óseas destructivas.
Impresión: Examen sinhallazgos significativos.